TC de tórax
Descripción de hallazgos: Defectos de llene en arterias segmentarias basal laeral y posterior derechas compatibles con trombos. Arteria pulmonar a nivel de la bifurcación de calibre normal. Cámaras cardiacas de tamaño normal, sin desviación de septo y con relación VD/VI menor a 1. Árbol tráqueo-bronquial principal permeable. Grandes vasos mediastínicos de trayecto y calibre normal. Foco de condensación en el segmento basal posterior del LID rodeado de un halo de vidrio esmerilado. No se observan nódulos pulmonares sospechosos. Derrame pleural marginal derecho. No se observa linfonodos mediastínicos aumentados de tamaño.
Impresión diagnóstica: Hallazgos compatibles con TEP, sin signos de sobrecarga ventricular derecha. Foco de condensación en el LID que puede corresponder a una hemorragia o un infarto pulmonar.